Informe de TC de tórax
Hallazgos: Arteria pulmonar permeable, dilatada, mide 3,8cm, adecuadamente contrastada (530UH). No se observa defectos de llene sugerentes de tromboembolismo pulmonar. Aorta permeable de calibre normal. Corazon aumentado de tamaño, con relación VD/VI mayor de 1. Traquea y bronquios principales permeables. Pulmones disminuidos de volumen. Se observa compromiso intersticial difuso caracterizado por opacidades reticulares e imagenes en panal de abejas de predominio basal y periférico, asociado a bronquiectasias por tracción. Hay algunas areas en vidrio esmerilado en pulmon derecho, especialmente en el lóbulo superior. No se identifica foco de condensación actualmente. No se observa derrame pleural.
Impresión: Examen sin signos de tromboembolismo pulmonar. Signos de hipertensión pulmonar. Enfermedad intersticial pulmonar difusa, con elementos sugerentes de UIP. Las áreas de vidrio esmerilado podrian estar en contexto de patología de base o representar cambios inflamatorios en evolucion.